TC de tórax
Hallazgos: Cáncer testicular en seguimiento, último examen para comparar de septiembre de 2018. Hallazgos. Vía aérea principal permeable. No se observa focos de condensación ni nódulos pulmonares. No se identifica derrame pleural ni nódulos pleurales. Glándula tiroides aumentada de tamaño, con pequeños nódulos a derecha, uno de ellos hiperdenso de 10 mm. Grandes vasos mediastínicos permeables y de calibre normal. Corazón de tamaño normal. No se observa derrame pericárdico. Presencia de tejido tímico en mediastino anterior, posiblemente por hiperplasia. No se observaron adenopatías. Sin lesiones óseas de carácter agresivo.
Impresión diagnóstica: Sin evidencia de diseminación secundaria. Bocio nodular.